TC de tórax

Antecedentes clínicos:
Neoplasia de colon en control. Se dispone de estudios previos para comparar.

Hallazgos:
Tráquea y bronquios permeables. Cicatriz parenquimatosa superior izquierda. Granulomas calcificados. Enfisema pulmonar. No se observan focos de condensación ni nódulos sospechosos. Dilatación vascular en el segmento basal posterior izquierdo que estaba presente previamente. Superficies pleurales normales. Aorta torácica y arteria pulmonar de calibre conservado. Vía venosa en vena cava superior. Corazón de tamaño normal Linfonodos hiliares y mediastínicos de tamaño normal. Estructura ósea sin lesiones destructivas o infiltrativas.

Impresión:
Examen sin hallazgos sugerentes de diseminación en el tórax. Resto del estudio sin cambios.